INFORME DE TC DE TÓRAX
DESCRIPCIÓN DE HALLAZGOS: Vía aérea principal permeable. Ascenso del hemidiafragma derecho. Persiste enfermedad pulmonar difusa caracterizada por opacidades reticulares de predominio periférico y basal, asociadas a bronquiectasias y bronquiolectasias por tracción y tenues opacidades en vidrio esmerilado, sin variaciones significativas respecto a estudio previo. No se observa panalización. No se observa focos de condensación. No se observa derrame pleural ni neumotórax. Grandes vasos mediastínicos de calibre conservado, con algunas placas de ateroma parietales aórticas. Corazón de tamaño normal. Linfonodos mediastínicos paratraqueales inferiores bilaterales, subaórticos, paraesofágicos y retrocrurales levemente aumentados de tamaño. Reservorio en pared torácica anterior izquierda con catéter con extremo en la confluencia venosa yugulosubclavia izquierda.
IMPRESIÓN: Examen sin evidencias de diseminación intratorácica de enfermedad de base. Enfermedad pulmonar difusa con fibrosis, con patrón de posible UIP, sin variaciones significativas respecto a examen previo.